Tomografía computada de tórax
Descripción de hallazgos: La aorta presenta un flap de disección que compromete aorta ascendente desde la raíz aórtica, sin extensión al origen de los troncos supraaórticos, que nacen a partir del lumen verdadero. El lumen falso determina disminución de calibre del verdadero hasta en un 80% aproximadamente en la raíz de la aorta. La aorta ascendente alcanza un diámetro de hasta 53 mm. Las arterias coronarias nacen del lumen verdadero. Calcificaciones coronarias en coronaria derecha y descendente anterior. El tronco de la arteria coronaria izquierda impresiona de calibre normal. No se visualiza medio de contraste en el tercio distal de la descendente anterior, posiblemente secundario a compresión por derrame pericardico. El flap de disección se insinúa en la región sinusal y el plano valvular. Extravasación de medio de contraste a partir del lumen falso en el plano aorto-pulmonar, sugerente de sangrado activo. Extenso compromiso ateromatoso caracterizado por placas calcificadas e hipodensas parietales aórticas. En el arco aórtico se observa una ulcera penetrante con una dilatación aneurismática sacular asociada , contenida con gran hematoma intramural de 36 mm de espesor máximo, que se extiende al mediastino posterior, determinando compresión de la tráquea y desviación del esófago hacia anterior. Moderada a severa cantidad de liquido pericardico que determina marcada compresión del tronco de la arteria pulmonar, que mide 14 mm de diámetro, reflejando signos de taponamiento. Linfonodos mediastínicos de tamaño normal. Mínimo derrame pleural bilateral. Tráquea y bronquios principales permeables. Finas bandas atelectásicas subsegmentarias bibasales y pequeño foco condensación basal derecho. Marcados cambio degenerativo de la columna dorsal.
Impresión: Disección aórtica tipo Stanford A, sin extensión a los troncos supraaórticos, con las características descritas y con signos de sangrado activo en el plano aorto-pulmonar. Moderado a severo derrame pericardico con compresión del tronco de la arteria pulmonar. Ulcera penetrante en el arco aortico con hematoma intramural asociado. Dilatación de aorta ascendente. Marcada enfermedad ateromatosa aortocoronaria. Fina banda atelectásica de pequeño foco condensación basal derecho.